TC de tórax
Hallazgos: Árbol traqueo-bronquial principal permeable. Patrón reticular intralobulillar bilateral, de predominio periférico y de lóbulos inferiores, asociado a bronquiolectasias por tracción. Pequeñas zonas de atenuación en vidrio esmerilado periférico en segmentos anterior del LSD, lingular inferior y basal lateral bilateral. Nódulo pulmonar derecho de 6 mm, difusamente calcificado, de aspecto benigno, en el segmento superior del LID. Linfonodos mediastínicos paratraqueales inferiores y subaórticos de hasta 10mm. Linfonodos hiliares derechas calcificados. Superficies pleurales y pericardio sin alteraciones. Corazón de tamaño normal. Grandes vasos mediastínicos de trayecto y calibre normales. Aorta y subclavia izquierda con calcificaciones parietales. Colelitiasis
Impresión: Enfermedad pulmonar intersticial fibrosante. En el diagnóstico diferencial considerar fibrosis pulmonar idiopática (UIP) vs secundaria (neumonitis por hipersensibilidad, toxicidad a drogas entre otras). Ateromatosis aortica y subclavia izquierda. Colelitiasis